Hallazgos: Árbol traqueo bronquial permeable. Pulmones adecuadamente insuflados. No observo imágenes de condensación. Pequeño nódulo de 3 mm en el segmento medial del lóbulo medio, calcificado. Superficies pleurales y pericardio sin alteraciones. Corazón de tamaño normal. Grandes vasos mediastínicos de trayecto y calibre normal. Linfonodos mediastínicos hiliares de tamaño normal. Linfonodo calcificado infra aórtico. No se observan lesiones óseas traumáticas ni destructivas. Nódulo SSRR derecho de 28 mm en su diámetro mayor, con una densidad de 33 UH.
Impresión diagnóstica: Pequeño nódulo calcificado en el lóbulo medio de apariencia benigna. Nódulo supra renal derecho.